ANTECEDENTES CLÍNICOS: Síndrome de riñón pulmón.
HALLAZGOS: Al comparar con estudio anterior ha disminuido la densidad de las opacidades pulmonares en vidrio esmerilado bilaterales. No se han agregado focos de condensación u otras alteraciones. No se observan nódulos. Ha disminuido levemente el derrame pleural bilateral. Corazón y grandes vasos sin cambios. Linfonodos mediastínicos e hiliares de tamaño normal. Estructura ósea sin lesiones destructivas o infiltrativas.